TC de tórax

Descripción de hallazgos:
Aorta torácica de calibre y trayecto conservados en todos sus segmentos. Origen común del tronco arterial braquiocefálico y arteria carótida común izquierda, como variante anatómica. Troncos supraaórticos, tronco celíaco, arteria mesentérica superior y arterias renales permeables en su origen. Válvula aortica tricúspide. Presenta calcificaciones de los velos valvulares. Medidas de la aorta: Segmento Medida (mm) Anillo valvular aórtico 27 x 19 Porción sinusal 33 x 30 x 28 Unión sino-tubular 31 x 28 Aorta ascendente proximal 31 x 31 Aorta ascendente distal 30 x 30 Arco aórtico transverso 24 x 24 Arco aórtico distal 24 x 24 Istmo 25 x 24 Aorta descendente 23 x 20 Tronco de la arteria pulmonar de 27 mm de diámetro. Crecimiento de la aurícula izquierda, presenta un área de 29 cm2. Calcificación del anillo mitral y engrosamiento de sus velos valvulares. Arterias coronarias de origen y trayecto normales. Dominancia derecha. Linfonodos mediastínicos de tamaño normal. Superficies pleurales y pericardio sin alteraciones. Árbol traqueo-bronquial principal permeable. Pulmones sin imágenes de condensación ni nódulos sospechosos. Esqueleto torácico sin lesiones. Hernia de Bochdalek derecha con contenido adiposo, sin signos de complicación.

Impresión diagnóstica:
Signos de valvulopatía mitroaórtica. Dilatación de la aurícula izquierda.